TC de tórax
Hallazgos: Pulmones poco insuflados. Atelectasia del lóbulo inferior derecho y bandas atelectásicas de los segmentos basales del lóbulo inferior izquierdo. Derrame loculado hacia los segmentos posteriores del lóbulo superior derecho e izquierdo. Derrame pleural bibasal laminar. La aorta y la arteria pulmonar son de calibre normal. Corazón de tamaño normal. Catéter de hemodiálisis supraclavio derecho, con extremo distal insinuado en la vena cava inferior. Sonda enteral avanzando por esófago. Multiples adenopatias no confluentes en el mediastino, especialmente paratraqueal inferior , de hasta 9 mm. Imagen de un trombo alargado no oclusivo en la vena yugular interna izquierda, que se extiende a la confluencia.
Impresión diagnóstica: Derrame pleural loculado hacia ambos lóbulos superiores y bibasal laminar. Atelectasia del lóbulo inferior derecho y bandas atelectásicas en base izquierda. Trombo vena yugular izquierda, no oclusivo. Adenopatías mediastínicas.